Informe de TC de tórax

Antecedentes clínicos:
Adenocarcinoma duodenal.

Descripción de hallazgos:
Tráquea y bronquios permeables, de calibre conservado. Parénquima pulmonar sin focos de condensación. Pequeño nódulo pulmonar derecho del lóbulo inferior de 5 mm. Superficies pleurales normales. Aorta torácica y arteria pulmonar de calibre conservado. Aterosclerosis aórtica. Corazón de tamaño normal. No se observan linfonodos hiliares o mediastínicos aumentados de tamaño. Estructura ósea sin lesiones.

Impresión:
Pequeño nódulo pulmonar derecho naturaleza indeterminada, con mayor probabilidad un hallazgo benigno.